Hallazgos:
Examen limitado parcialmente por artefacto de movimiento. Tubo endotraqueal a 32 mm de la carina. Secreciones mucosas en el bronquio principal izquierdo. Atelectasia lobar inferior derecha y de los segmentos basales del lóbulo inferior izquierdo. Derrame pleural bilateral, de leve cuantía. Pericardio sin alteraciones. Adenopatías de hasta 13 mm paraaórtica y paratraqueal inferior derecha. Corazón de tamaño aumentado. Grandes vasos mediastínicos de trayecto y calibre normales. Placas ateromatosas calcificadas en el arco aórtico, tronco braquiocefálico derecho y en arterias subclavias. Esqueleto torácico sin lesiones infiltrativas evidentes. Fracturas costales antiguas en arcos anteriores derechos. Catéter yugular izquierdo, con extremo distal en vena cava superior. Sonda enteral con extremo distal avanzado al abdomen.

Impresión diagnóstica:
Atelectasias lobar inferior derecha y de segmentos basales del lóbulo inferior izquierdo. Derrame pleural bilateral leve. Adenopatías paraaórtica y paratraqueal inferior derecha. Ateromatosis aórtica y de vasos supraaórticos.